Informe de TC de tórax
Hallazgos: Árbol tráqueo-bronquial principal permeable. Secreciones endotraqueales que se movilizan con la tos. No se observa imágenes de condensación ni nódulos. Enfisema centrolobulillar y paraseptal bilateral, de predominio en lóbulos superiores. Algunas bronquiectasias cilíndricas en el lóbulo medio. Bandas parenquimatosas densas en lóbulo medio y lóbulos inferiores, con algunos fenómenos de retracción del parénquima adyacente. Engrosamiento del intersticio axial y septal bilateral, mayor en lóbulos inferiores. Densidades cálcicas puntiformes en la periferia del lóbulo inferior inferior, inespecíficas. Derrame pleural bilateral, mayor a derecha. Tronco de la arteria pulmonar levemente aumentado de calibre, hasta 31 mm. Aorta de calibre normal, con calcificaciones parietales y en troncos supraaórticos. Extensa calcificación de arterias coronarias. Corazón levemente aumentado de tamaño. Moderada cantidad de líquido pericárdico. Linfonodos mediastínicos de hasta 10 mm paratraqueales inferiores bilaterales, subcarinales, prevasculares, periesofágicos y retrocrurales derechos. Signos de fracturas antiguas de arcos costales derechos.
Impresión diagnóstica: Derrame pleural bilateral leve mayor a derecha. Moderado derrame pericárdico. Algunos signos de edema intersticial pulmonar. Enfisema pulmonar. Leve aumento de calibre del tronco de la arteria pulmonar. Linfonodos mediastínicos levemente aumentados de tamaño. Ateroesclerosis aórtica, de troncos supraaórticos y de arterias coronarias.